Informe de TC de tórax

Descripción de hallazgos:
Examen técnicamente adecuado, con buena opacificación de la arteria pulmonar y ramas. No se observan defectos de llene abruptos en el árbol arterial pulmonar compatibles con trombos. Disminución progresiva del paso de contraste hacia las ramas subsegmentarias del lóbulo inferior derecho, que impresiona por fenómenos de flujo, observando realce homogéneo del parénquima pulmonar atelectasiado. Tronco de la arteria pulmonar 25 mm. Cámaras cardíacas de tamaño conservado, con relación VD/VI menor de 1. No se observa derrame pericárdico. Grandes vasos mediastínicos de trayecto y calibre habitual. Leve ateromatosis cálcica aórtica. No se observan linfonodos mediastínicos mayores de 10mm. Ha aumentado significativamente el derrame pleural derecho, siendo actualmente moderado, con componente cisural y densidad líquida. Se asocia con atelectasia de los segmentos basales del lóbulo inferior derecho. Bandas atelectásicas en los segmentos basales del LID Árbol traqueobronquial principal permeable. No se observan focos de condensación. Algunas de las opacidades nodulares en vidrio esmerilado se han resuelto. Quistes pulmonares bilaterales de pared fina de hasta 14 mm. Esqueleto óseo torácico sin lesiones de aspecto agresivo. Cambios postquirúrgicos de colecistectomía reciente, con área hipodensa hepática mal definida adyacente al lecho quirúrgico de 25 x 18 mm. Resto sin cambios.

Impresión:
Examen sin evidencias de tromboembolismo pulmonar agudo. Moderado derrame pleural derecho asociado atelectasia parcial del lóbulo inferior. Quistes pulmonares bilaterales. Leve ateromatosis aórtica. Cambios postquirúrgicos de colecistectomía reciente con área hipodensa hepática mal definida en el lecho quirúrgico. De estimarse necesario evaluar dirigidamente. Resolución de algunos nódulos en vidrio esmerilado.